TC de tórax

Hallazgos:
Vía aérea principal permeable. Enfisema centrolobulillar y paraseptal de predominio en ambos lóbulos superiores y basal derecho. Nódulo de 17 mm, sólido, de bordes bien definidos y lisos, con densidad grasa, sin calcificaciones, ubicado en la periferia del segmento basal lateral del lóbulo inferior derecho. Pequeño nódulo de 3 mm en el segmento anterior del lóbulo superior derecho. Corazón de tamaño normal. Pericardio normal. Aterosclerosis aórtica y coronaria. La aorta ascendente mide 36 mm y la descendente 31 mm. Dilataciones aneurismáticas de la aorta descendente, la mayor de ellas con diámetro máximo de 36 mm El tronco de la arteria pulmonar mide 26 mm. Pequeña dilatación focal proximal. Engrosamientos pleurales, la mayor en relación al arco anterior de la 2da costilla izquierda. No se observan adenopatías mediastínicas aumentadas de tamaño. Esqueleto torácico sin alteraciones.

Impresión:
Enfisema pulmonar. Nódulo pulmonar derecho compatible con hamartoma. Pequeño nódulo pulmonar derecho de naturaleza indeterminada. Dilataciones aneurismáticas de la aorta descendente y pequeña del tronco de la pulmonar. Placas pleurales bilaterales que puede ser secundarias a inhalación de asbesto. Ateromatosis aórtica y de arterias coronarias.